Informe de TC de tórax
Descripción de hallazgos: Vía aérea principal permeable. No se observan focos de condensación. Pequeños nódulos pulmonares periféricos menores de 3 mm en el lóbulo superior derecho y segmento basal lateral del LID, inespecíficos y sin cambios. No se observa derrame pleural. Grandes vasos del mediastino de calibre conservado. Calcificaciones parietales aórticas y en troncos supraaórticos. Corazón de tamaño normal. Calcificaciones coronarias. Linfonodos mediastínicos de tamaño normal. Tiroides aumentada de tamaño en forma difusa, de densidad heterogénea y con una imagen nodular hipodensa en el istmo de 10 mm. Marcapaso subcutáneo pectoral izquierdo con electrodos con extremos en aurícula y ventrículo derechos. Esqueleto torácico sin lesiones destructivas. Lesión quística de la cola del páncreas, de contornos lobulados, actualmente mide 38 mm en su mayor diámetro en el plano axial (medía 27 mm en tomografía de abdomen de 2013).
Impresión: Ateromatosis aorto-coronaria y de troncos supraaórticos. Bocio. Lesión quística de la cola del páncreas, de mayor tamaño que en examen previo.